Informe de TC de tórax
Hallazgos: Examen técnicamente adecuado, con buena opacificación de la arteria pulmonar y sus ramas. No se observan defectos de llene en el árbol arterial pulmonar compatibles con trombos. Tronco de la arteria pulmonar de 30 mm de diámetro. Cámaras cardiacas de tamaño conservado, con relación VD/VI < 1. Grandes vasos mediastínicos sin alteraciones. Placas ateromatosas calcificadas parietales marginales en arco y porción descendente de la aorta, y en tronco braquiocefálico derecho. Algunos linfonodos mediastínicos paratraqueales bilaterales aumentados de tamaño, que miden hasta 11 mm. Superficies pleurales y pericardio sin alteraciones. Árbol traqueo-bronquial principal permeable. Pulmones poco insuflados, sin imágenes de condensación ni nódulos mayores de 4 mm. Engrosamiento septal de predominio periférico y leve derrame pleural bilateral con pequeñas bandas atelectásicas bibasales. Esqueleto torácico sin lesiones traumáticas ni infiltrativas evidentes. En porciones visibles del abdomen se aprecia un pequeño cálculo renal izquierdo de 3mm.
Impresión: Examen sin evidencias de tromboembolismo pulmonar. Signos de hipertensión y edema pulmonar. Derrame pleural bilateral. Ateromatosis aórtica. Linfoadenopatías paratraqueales.